Informe de TC de tórax
Descripción de hallazgos: Árbol tráqueo bronquial principal permeable. Pulmones adecuadamente insuflados. No se observan imágenes de condensación ni nódulos pulmonares. Superficies pleurales y pericardio de aspecto normal. Corazón de tamaño normal. Aorta ascendente de calibre normal, mide 24 mm. El tronco de la arteria pulmonar, mide 20 mm. No se observa linfonodos mediastínicos aumentados de tamaño. Tejido tímico remanente retro esternal. Esqueleto torácico sin lesiones.
Impresión: Examen sin hallazgos patológicos.